TC de tórax
Hallazgos: Se logra adecuado contraste a nivel de arteria pulmonar y sus ramas segmentarias. No se identifican defectos de llene endoluminales compatibles con trombos. Arteria pulmonar aumentada de calibre, mide hasta 33 mm de diámetro maximo, previo a la bifuracion. La relación ventrículo derecho - ventrículo izquierdo es menor a 1 y no se observa desviación del tabique interventricular hacia la izquierda. Vasos mediastínicos de trayecto y calibre conservado. Aorta torácica con algunas calcificaciones parietales. Corazón de tamaño normal, sin derrame pericardico. Árbol tráqueo-bronquial principal de calibre normal y permeable. Enfisema centrolobulillar con formación de algunas bulas, de predominio en ambos ápices pulmonares. En el lóbulo superior derecho se observa un nódulo de contornos especulados que mide 10 mm. Nodulos subpleurales y subcisurales derechos de hasta 8 mm. Atelectasia del lóbulo medio derecho. Leve derrame pleural derecho. Adenopatía paraórtica de 12 mm.
Impresión: Examen negativo para tromboembolismo pulmonar. Nódulo pulmonar en el lóbulo superior derecho, de aspecto sospechoso. Enfisema pulmonar. Signos de hipertension pulmonar. Atelectasia del lóbulo medio derecho. Leve derrame pleural derecho Ateromatosis aortica.